TC de tórax
Descripción de hallazgos: Árbol traqueo-bronquial principal permeable. Leve engrosamiento de las paredes bronquiales. Focos de vidrio esmerilado bilaterales que marginan a nódulos sólidos de distribución aleatoria, los de mayor tamaño en segmento posterior del LSD de 15 mm (imagen 173) que destaca por marginarse por amplia opacidad en vidrio esmerilado, en segmento basal posterior del LII de 15 mm (imagen 261) y 9 mm (imagen 293). Enfisema paraseptal substancial y centroacinar confluente. Vidrio esmerilado subpleural de predominio en lóbulos inferiores asociado a quistes aéreos en segmentos superiores. Superficies pleurales y pericardio sin alteraciones. Corazón de tamaño normal. Calcificaciones coronarias y en plano valvular aórtico. Tronco de la arteria pulmonar y aorta torácica de calibre normal. Placas mixtas aórticas y en troncos supraaórticos. Masa polilobulada en el mediastino medio, centrada en el espacio aortopulmonar con extensión al hilio izquierdo que realza de forma heterogénea con centro hipodenso de aspecto necrótico, mide aproximadamente 68 x 58 x 67 mm en ejes anteroposterior, transverso y cefalocaudal respectivamente. Rodea y disminuye de calibre la vena pulmonar superior izquierdo, con flujo filiforme de sus ramas para el lóbulo superior izquierdo. Rodea la arteria pulmonar izquierda y sus ramas para el lóbulo superior izquierdo, siendo filiforme para el segmento anterior. Discreta disminución d calibre de bronquios apicoposteriores del LSI. Adenopatías paratraqueal inferiores de 15 mm, paratraqueal superior derecha de 10 mm e hiliares izquierdas de 10 mm. Pequeño nódulo tiroideo derecho de 3 mm. Esqueleto torácico sin lesiones de aspecto agresivo.
Impresión diagnóstica: Masa necrótica mediastínica aortopulmonar - hiliar izquierda de aspecto neoplásico, que rodea disminuyendo de calibre los vasos hiliares venosos y arteriales. Se asocia a nódulos pulmonares bilaterales y adenopatías mediastínicas e hilares de aspecto secundario. Tanto la masa como los nódulos pulmonares se encuentran marginados por vidrio esmerilado, sugerentes de focos de hemorragia alveolar. Severo enfisema pulmonar y signos de neumonía descamativa asociados al hábito tabáquico. Ateromatosis aortocoronaria y supraaórtica.